Tomografía computada de tórax

Hallazgos:
Árbol traqueo-bronquial principal permeable. No se observan focos de condensación ni nódulos sospechosos. Opacidades bibasales de aspecto atelectásico. Superficies pleurales y pericardio sin alteraciones. Corazón de tamaño normal. Grandes vasos mediastínicos de trayecto y calibre normales. No se observa adenopatías mediastínicas. Fracturas no desplazadas de las apófisis espinosas desde T4 hasta T10

Impresión diagnóstica:
Fracturas no desplazadas de las apófisis espinosas desde T4 hasta T10.